Informe de TC de tórax
Hallazgos: Árbol traqueo-bronquial principal permeable. Pulmones adecuadamente insuflados, sin imágenes de condensación ni nódulos. Superficies pleurales y pericardio sin alteraciones. Corazón de tamaño normal. Ateromatosis coronaria. Grandes vasos mediastínicos de calibre normales, con origen común del tronco arterial braquiocefálico y de la arteria carótida común izquierda como variante la normalidad. Placas parietales calcificadas de la aorta, arco aórtico y de la arteria subclavia izquierda. No se observan linfonodos mediastínicos aumentados de tamaño. Esqueleto torácico sin lesiones traumáticas ni de aspecto agresivo, en particular no se identifican fracturas costales izquierdas. Nódulo tiroideo izquierdo de 3 cm. Incidentalmente se identifica leve disminución del grosor cortical de ambos riñones.
Impresión diagnóstica: Examen sin hallazgos sugerentes de trauma torácico. Ateromatosis aorto-coronaria y de la arteria subclavia izquierda. Nódulo tiroideo izquierdo. Signos de nefropatía médica bilateral.